TC DE TÓRAX

HALLAZGOS:
Vía aérea central permeable. Pequeño nódulo de 2 mm en la pared posterior de la tráquea proximal que no se moviliza con la tos. Algunas bronquiectasias cilindricas y varicosas en segmento posterior del LSD, basal medial del LID y principalmente a nivel del segmento superior del LII, asociadas a múltiples pequeñas imágenes nodulares compatibles con impactación de la vía aerea pequeña y asociada a signos de bronquiolitis constrictiva deretminadoas por áreas de menor densidad y menor representación de las estructuras vasculares. No se observan imágenes de condensación. Se observa un pequeño nódulo pulmonar en el lóbulo superior derecho de 5mm. No se observa derrame pleural ni neumotórax. Grandes vasos mediastínicos de trayecto y calibre normales. Corazón de tamaño normal. No se observan linfonodos mediastínicos aumentados de tamaño. No se observa derrame pericárdico. Pequeña imagen cistoidea humeral izquierda de aspecto no agresivo de 1.2 cm de diámetro.

IMPRESIÓN DIAGNÓSTICA:
Nódulo pulmonar del lóbulo superior derecho de naturaleza indeterminada. Signos de enfermedad de vía aérea en las ubicaciones descritas. Pequeño nódulo de la pared membranosa de la tráquea proximal.